Tomografía computada de tórax
Hallazgos: Examen técnicamente adecuado, con buena opacificación de la arteria pulmonar y sus ramas. No se observan defectos de llene en el árbol arterial pulmonar compatibles con trombos. Tronco de la arteria pulmonar de 22 mm de diámetro. Cámaras cardiacas de tamaño conservado, con relación VD/VI < 1. Ateromatosis coronaria. No hay derrame pericárdico. Grandes vasos mediastínicos sin alteraciones. Placas de ateroma hipodensas, irregulares, algunas ulceradas, en aorta y arteria subclavia izquierda. No se observan linfonodos mediastínicos aumentados de tamaño. Árbol traqueo-bronquial principal permeable. Nódulos sólidos en lóbulo medio (3) de hasta 8 mm (imágenes 153 y 172), segmento superior del LID de6 mm (imagen 124) y segmento superior del LII de 5 mm (imagen 131). Tenues opacidades subpleurales en vidrio esmerilado en lóbulo medio. Leve derrame pleural izquierdo, hipodenso, sin signos de loculación, con atelectasia pasiva del segmento basal posterior. Bandas atelectásicas basales derechas
Impresión diagnóstica: Examen sin evidencias de tromboembolismo pulmonar. Ateromatosis aórtica y de la arteria subclavia izquierda, con placas de aspecto vulnerable, sin estenosis significativa. Ateromatosis coronaria. Leve derrame pleural izquierdo, sin signos de loculación. Nódulos sólidos pulmonares bilaterales, de aspecto indeterminado.